Hallazgos:
Árbol traqueo-bronquial principal permeable. Leve estenosis de traquea subglotica. Pulmones poco insuflados , no se observan imágenes de condensación ni nódulos. Leve derrame pleural izquierdo. Aumento de tamaño cardiaco. Leve derrame pericárdico. Grandes vasos mediastínicos de trayecto y calibre normales. Placas de ateroma calcificadas aórticas. Nódulo mamario izquierdo de 22 mm, de contornos lobulados y algunas áreas espiculadas, ubicado en cuadrantes internos, asociado a engrosamiento y aumento de atenuación de plano dérmo-epidérmico y del tejido celular subcutáneo. Hay otros dos nodulos mas caudales de 8 mm cada uno. Múltiples adenopatías mediastinicas confluentes y de contornos mal delimitados, cervicales inferiores, prevasculares, paraesofágicas, mediastínicas superiores derechas e izquierdas, retropectorales y axilares izquierdas de hasta 27 mm. Dichas adenopatias rodean al troco venoso izquierdo y determinan estenosis significativa de la confluencia con la yugular interna izquierda, con colaterales regionales. Pequeña hernia hiatal por deslizamiento. Esqueleto torácico sin lesiones de aspecto agresivo.

Impresión diagnóstica:
Adenopatías de aspecto neoplásico cervicales inferiores, axilares y mediastínicas de predominio a izquierda. Nódulos mamarios izquierdos de aspecto sospechoso de neoplasia. Estenosis de la confluencia yugulo-subclavia izquierda. Leve estenosis de traquea subglotica. Leve derrame pleural izquierdo. Cardiomegalia. Derrame pericárdico leve. Ateromatosis aórtica. Pequeña hernia hiatal.